Descripción de hallazgos: Árbol tráqueo-bronquial principal permeable. Pulmones sin imágenes de condensación. Nódulos pulmonares de 2 mm en el segmento apicoposterior (imagen 61, serie 1) y de 5 mm en segmento anterior del lóbulo superior izquierdo (imagen 117, serie 1), sin cambios significativos respecto a estudio previo. No han aparecido nuevos nódulos. Grandes vasos mediastínicos de trayecto y calibre normal. No se observa derrame pleural ni pericárdico. No se observa linfonodos mediastínicos ni axilares aumentados de tamaño. Corazón de tamaño normal. Esqueleto sin evidencia de lesiones traumáticas ni infiltrativas. Reservorio de quimioterapia en región superior izquierda del tórax con catéter con su extremo distal en vena cava superior.
Impresión: Pequeños nódulos pulmonares izquierdos sin cambios respecto al examen previo.